Tomografía computada de tórax
Descripción de hallazgos: Árbol traqueo bronquial principal permeable. No se observa focos de condensación ni nódulos sospechosos. Opacidades en banda en el LII. Pequeño nódulo de 2 mm en segmento apical de lóbulo superior derecho compatible con impactación mucosa de la vía aérea distal. No se observa derrame pleural ni neumotórax. Grandes vasos mediastínicos y corazón sin cambios. No se observan adenopatías hiliares ni mediastínicas. Persiste linfonodo de 10 mm adyacente al esofágo inferior, sin cambios significativos. Reservorio para quimioterapia en región pectoral izquierda con extremo distal aparentemente en la vena innominada. En este control no se logra identificar el pequeño trombo en el tronco braquiocefálico. No se identifica lesiones óseas en este estudio.
Impresión diagnóstica: Examen sin evidencia de diseminación intratorácica de su patología de base.